Descripción de hallazgos:
Árbol traqueo-bronquial principal permeable. Pulmones adecuadamente insuflados, sin imágenes de condensación. Nódulo de 4 mm en el segmento anterior del LSD, de 3 mm en el segmento lateral del lóbulo medio, paracisural poligonal de 4 mm en el segmento superior del LID, paracisural poligonal de 4 mm en el segmento superior del LII, de 3 mm en el segmento basal ántero-medial del LII y de 3 mm en el segmento basal lateral del LII. Todos estables respecto a control previo. Superficies pleurales y pericardio sin alteraciones. Corazón de tamaño normal. Grandes vasos mediastínicos de trayecto y calibre normales. No se observan linfonodos mediastínicos aumentados de tamaño. Esqueleto torácico sin lesiones.

Impresión:
Nódulos pulmonares de aspecto benigno, estables en mas de dos años de control.